Tomografía computada de tórax

Antecedentes clínicos:
Dolor toracoabdominal. Obs masa mediastínica.

Descripción de hallazgos:
Examen realizado en espiración, lo que dificulta parcialmente la evaluación. No se identifican focos de condensación. Atelectasias posteriores e inferiores bilaterales. Superficies pleurales normales. Ascenso del hemidiafragma derecho y atelectasia pasiva en el lóbulo medio. Aorta torácica de trayecto y calibre normal. Placas de ateroma en la pared aórtica y troncos supraaórticos. Aumento de calibre de la arteria pulmonar, mide 33 mm. Corazón de tamaño normal. Defecto de llene en la orejuela izquierda compatible con un trombo. Calcificaciones en el anillo de la válvula mitral. Leve cantidad de líquido pericárdico. Adenopatías mediastínicas lateralizadas a derecha, subcarinal e hiliares derechas, de hasta 14 mm de diámetro. Linfonodos paracardíacos discretamente aumentados de tamaño. Estructura ósea sin lesiones destructivas o infiltrativas.

Impresión:
Ascenso diafragmático derecho. Atelectasias basales. Mínimo derrame pleural izquierdo. Adenopatías mediastínicas e hiliares derechas. Trombo en la orejuela izquierda. Aumento de calibre de la arteria pulmonar.